Informe de TC de tórax

Hallazgos:
Árbol traqueo-bronquial principal permeable. Se identifican dos imágenes de condensación pulmonares izquierdas, de aspecto masiforme, la de mayor tamaño en el segmento anterior del lóbulo superior izquierdo mide 56 x 57 mm en el plano axial. Además se identifican al menos tres nódulos pulmonares derechos, no cavitados, el mayor de 22 mm en el segmento apical del lóbulo superior derecho (imágenes 31, 116 y 152). Las lesiones impresionan respetar vasos y bronquios. Retículo subpleural en porción declive de ambos lóbulos inferiores, asociado a vidrio esmerilado de distribución peribroncovascular basal derecha. No se observa derrame pleural ni pericárdico. Corazón de tamaño normal. Grandes vasos mediastínicos de trayecto y calibre normales. Adenopatía paratraqueal izquierda de 10 mm de eje menor. No identifico otros linfonodos mediastínicos mayores de 10 mm. Esqueleto torácico sin lesiones.

Impresión:
Hallazgos descritos en relación a masas y nódulos pulmonares bilaterales, puede estar en contexto vasculitis - hemorragia alveolar como primera posibilidad. Parece menos posible origen neoplásico. Retículo subpleural bibasal puede estar en contexto de hipoinsuflación. Adenopatía paratraqueal inferior izquierda